Informe de TC de tórax
Hallazgos: Árbol tráqueo-bronquial principal permeable. Bronquiectasias e imágenes de aspecto residual hacia el vértice derecho y en menor medida en el segmento anterior del lóbulo superior izquierdo. Bronquiectasias cilíndricas en el segmento superior del lóbulo inferior derecho, asociadas a densidades centrolobulillares sugerentes de impactación mucosa de la vía aérea pequeña, Áreas de enfisema paraseptal hacia la periferia y posterior del lóbulo inferior derecho, el que se extiende por un área aproximada de 7 x 2.5cm . No se observa derrame pleural. Grandes vasos mediastínicos de calibre normal. Como variante anatómica se observa origen común del tronco arterial braquiocefálico derecho y de la carótida común izquierda. Calcificaciones parietales del arco aórtico y de la aorta descendente. Adenopatía subcarinal calcificada. Corazón de tamaño normal. Espondilosis dorsal multisegmentaria con cambios de aspecto degenerativo. Aumento de tamaño de la glándula tiroidea.
Impresión diagnóstica: Lesiones de aspecto cicatricial en ambos lóbulos superiores asociadas a bronquiectasias por tracción. Bronquiectasias cilindricas e impactación de vía aérea pequeña en el segmento superior del lóbulo inferior derecho. Enfisema derecho. Ateromatosis calcica de aorta torácica. Bocio.